Hallazgos:
Aorta torácica de calibre y trayecto conservados en todos sus segmentos. Mide 19 mm en el anillo valvular aórtico, 29 mm en la porción sinusal, 25 mm en unión sin tubular, 20 mm en aorta descendente y alcanza un calibre máximo de 32 mm en la aorta ascendente proximal. Pequeña placa ateromatosa calcificada en arco aórtico. Vasos arteriales supraaórticos de calibre y trayecto normales. El tronco de la arteria pulmonar mide hasta 29 mm. Venas axilares permeables, con leve disminución de calibre. Ambas venas subclavias, vena innominada y vena cava superior, permeables, de calibre conservado. Prótesis vasculares en segmentos visibles de extremidades superiores, trombosadas. Corazón de tamaño normal. Ateromatosis de arterias coronarias. No se observan trombos intracavitarios. No se observan adenopatías mediastínicas. Pericardio sin alteraciones. No se observa derrame pleural significativo. Árbol traqueo-bronquial principal permeable. Pulmones sin imágenes de condensación ni nódulos sospechosos. Pequeños opacidades lineales atelectásicas bibasales. Cambios degenerativos en columna dorsal, articulaciones esternoclaviculares y esternocondrales. Hernia hiatal por deslizamiento. Vía venosa yugular derecha, con extremo distal en vena cava superior.

Impresión:
Signos de trombosis de prótesis vasculares visibles en extremidades superiores. Ateromatosis aortocoronaria. Hernia hiatal.